Tomografía computada de tórax
Hallazgos: Árbol tráqueo-bronquial principal permeable. Pulmones adecuadamente insuflados, sin imágenes de condensación. La opacidad pulmonar adyacente al clip quirúrgico en el LSI no presenta variaciones. Las opacidades adyacentes que habían aparecido en control previo, han aumentado de tamaño. Actualmente mide 12 mm de diámetro (medía 6 mm). En esa zona se observa además un nódulo periférico de 5 mm que en control previo prácticamente era imperceptible. Nodulo con atenuación en vidrio esmerilado de aproximadamente 8mm. en segmento posterior del LSD, sin variación. Pequeños nódulos pulmonares bilaterales de hasta 4 mm, sin cambios. Algunas áreas bilaterales de enfisema centrolobulillar. No se observa áreas de engrosamiento ni derrame pleural. No se observa linfonodos mediastínicos aumentados de tamaño. Grandes vasos mediastínicos de trayecto y calibre normal. Corazón de tamaño normal.
Impresión diagnóstica: Cambios post quirúrgicos en lóbulo superior izquierdo por resección de lesión nodular. Crecimiento de lesión nodular adyacente. Nódulos pulmonares de naturaleza indeterminada sin cambios.